TC de tórax

Hallazgos:
Tráquea y bronquios principales permeables, de calibre normal. Pulmones bien insuflados, sin imágenes de condensación. Nódulo pulmonar sólido con centro radiolúcido adosado a la cisura y localizado en el segmento apicoposterior del lóbulo superior izquierdo, sin cambios de tamaño ni densidad respecto estudios previos desde el 2013 (imagen 90). No se observan otros nódulos pulmonares mayores de 3 mm. Corazón de tamaño normal. Pericardio sin alteraciones. Calcificaciones coronarias. Grandes vasos mediastínicos de trayecto y calibre normal. Placa calcificada en arco aórtico. No se observan adenopatías mediastínicas. Linfonodos calcificados hiliares izquierdos. Esqueleto torácico sin lesiones destructivas. Leves cambios degenerativos de columna vertebral dorsal. Nódulo hipodenso en el lóbulo tiroideo izquierdo de 6 mm.

Impresión:
Nódulo pulmonar izquierdo estable desde 2013, benigno. Ateromatosis aortocoronaria. Nódulo tiroideo izquierdo.